Hallazgos: Árbol traqueo-bronquial principal permeable. Pulmones adecuadamente insuflados, sin imágenes de condensación. Nódulos pulmonares sólidos entre 3 y 4 mm, p.ej. en lóbulo superior izquierdo (imágenes 110, 115, 121, 129), en segmentos superiores del lóbulo inferior derecho (imagen 170) y izquierdo (imagen 196) y uno de mayor tamaño de 6 mm en la língula (imagen 137). Superficies pleurales y pericardio sin alteraciones. Corazón de tamaño global conservado, con signos de dilatación de la aurícula izquierda. Velos valvulares aórticos engrosados y con algunas calcificaciones. Calcificaciones en vasos coronarios. Aorta torácica ascendente dilatada, alcanza un calibre de 42mm. Placas atermoatosas parcialmente calcificadas en aorta y vasos supraaórticos. Vasos carotídeos elongados. Dilatación del tronco de la arteria pulmonar, mide 40 mm. Pequeña adenopatía epipericárdica derecha de 8mm. No se observan otros linfonodos mediastínicos ni axilares aumentados de tamaño. Esqueleto torácico sin lesiones agresivas evidentes. Secuelas de fracturas en algunos arcos costales anteriores bilaterales.
Impresión diagnóstica: Nódulos pulmonares indeterminados. Pequeña adenopatía epipericárdica, indeterminada. Leve dilatación de aorta ascendente. Ateromatosis aortocoronaria y de vasos supraaórticos. Crecimiento auricular izquierdo. Engrosamiento y calcificaciones en velos valvulares aórticos. Dilatación del tronco arterial pulmonar.